TC de tórax

Descripción de hallazgos:
Examen técnicamente adecuado, con buena opacificación de la arteria pulmonar y sus ramas. No se observan defectos de llene en el árbol arterial pulmonar compatible con trombos. El tronco de la arteria pulmonar mide 31 mm de diámetro. Las cámaras cardíacas son de tamaño conservado, con relación VD-VI menor a uno. Grandes vasos mediastínicos sin alteraciones. Linfonodos aumentados de tamaño en hilio izquierdo. Leve derrame pleural a izquierda de mayor cuantía que examen previo. Pericardio sin alteraciones. Condensación del lóbulo inferior izquierdo, que impresiona de leve mayor cuantía que examen previo, asociada a impactacion mucosa en bronquios segmentarios. Atelectasia basal subsegmentaria derecha. Las densidades en vidrio esmerilado peribronquiales en el campo pulmonar derecho no presentan cambios significativos. Arbol traqueo-bronquial principal permeable. El resto del examen no presenta cambios significativos para consignar.

Impresión:
Examen sin evidencias de tromboembolismo pulmonar. Condensación del lóbulo inferior izquierdo asociado a leve derrame pleural, de leve mayor cuantía que en examen del día previo. Atelectasia subsegmentaria basal y densidades en vidrio esmerilado derechas, sin cambios significativos.